Informe de TC de tórax

Hallazgos:
Árbol tráqueo bronquial principal permeable. Tráquea de calibre aumentado, con una dilatación focal de 34 mm en el diámetro anteroposterior, en el segmento proximal, con una extensión de 38 mm. No se observa foco de condensación ni nódulos sospechosos. Opacidades en banda pulmonares subpleurales en los ángulos costo-vertebrales, que persisten en adquisición en prono, inespecíficas. Superficies pleurales y pericardio sin alteraciones. Corazón de tamaño normal. Grandes vasos mediastínicos de calibre y trayecto conservados. Ateromatosis aortocoronaria. No se observa linfonodos mediastínicos aumentados de tamaño. Linfonodos axilares bilaterales levemente aumentados de tamaño hasta 15 mm. Esqueleto torácico sin lesiones líticas ni infiltrativas evidentes. Cambios degenerativos vertebrales multisegmentarios. Imágenes hipodensas hepáticas y renales izquierdas, de aspecto quístico. Nefrolitiasis bilateral no obstructiva, con cálculo de mayor tamaño de 3 mm a derecha.

Impresión:
Pequeñas adenopatías axilares bilaterales, inespecíficas. Dilatación traqueal. Ateromatosis aortocoronaria.